INFORME DE TC DE TÓRAX

DESCRIPCIÓN DE HALLAZGOS:
Vía aérea principal permeable. No se observa focos de condensación ni nódulos pulmonares, salvo pequeño nódulo calcificado basal derecho, benigno. Superficies pleurales lisas, sin derrame. Grandes vasos mediastínicos permeables y de calibre normal. Corazón de tamaño normal, no se observa derrame pericárdico. No se identificaron adenopatías. Nódulo mamario derecho sólido de contornos algo lobulados, con realce tras la administración de medio de contraste, en el espesor del tejido glandular en el cuadrante inferior interno, de aproximadamente 21 x 13 mm y otro adyacente más pequeño de similares características. Sin lesiones óseas de carácter agresivo.

IMPRESIÓN DIAGNÓSTICA:
Nódulo mamario derecho.